Informe de TC de tórax
Hallazgos: Artefacto de movimiento respiratorio e hipoventilación que limita parcialmente la evaluación. Aorta torácica de calibre y trayecto normal en todos sus segmentos visualizados. Presenta placas de ateroma calcificadas. No se observan signos de disección ni hematomas murales. En este estudio no dirigido se identifican numerosos defectos de llene en arteria pulmonar derecha y en arterias lobares, segmentarias y subsegmentarias del pulmón derecho, observándose dilatación de algunas de las arterias comprometidas. Corazón de tamaño normal. Relación VD/VI menor de 1. Calcificaciones en arterias coronarias. El tronco de la arteria pulmonar mide 27 mm. Vasos supraaórticos elongados, de calibre conservado. Tráquea y bronquios principales permeables. Múltiples nódulos pulmonares sólidos espiculados e irregulares bilaterales de distribución predominantemente periférica y en menor cuantía peribroncovasculares de hasta 23 mm. Algunos nódulos asocian engrosamiento intersticial irregular y amputación de ramas de la arteria pulmonar, esto último particularmente en lóbulo superior derecho. No se observa derrame pleural ni pericárdico. Adenopatías en ambos hilios pulmonares mayores a derecha y paratraqueal superior derecho de hasta 11 mm. Linfonodos paracardíaco derecho y retrocrurales de hasta 5 mm. Esqueleto torácico sin lesiones de aspecto destructivo evidentes. Secuelas de fracturas costales izquierdas.
Impresión diagnóstica: Tromboembolismo pulmonar agudo de ramas principal y segmentarios del pulmón derecho, sin signos de sobrecarga ventricular derecha. Múltiples nódulos espiculados pulmonares bilaterales de aspecto metastásico. Adenopatías hiliares bilaterales y mediastínicas, y engrosamiento septal irregular, posiblemente por compromiso secundario. Ateromatosis aortocoronaria. En segmentos visualizados del abdomen se identifica una masa pancreática de aspecto neoplásico asociado múltiples metástasis hepáticas y adenopatías mesentéricas.